INFORME DE TC DE TÓRAX

HALLAZGOS:
Examen técnicamente adecuado, con buena opacificación de la arteria pulmonar y sus ramas. No se observan defectos de llene en el árbol arterial pulmonar compatibles con trombos. Tronco de la arteria pulmonar de 22 mm de diámetro. Cámaras cardiacas de tamaño conservado, con relación VD/VI < 1. Grandes vasos mediastínicos de calibre conservado. No se observan linfonodos mediastínicos aumentados de tamaño. Superficies pleurales y pericardio sin alteraciones. Árbol traqueo-bronquial principal permeable. Leve engrosamiento bronquial. Tapones mucosos bronquios segmentario lingular inferior, segmento medial del lóbulo medio y segmentos basales lateral, posterior y medial derechos. Pulmones adecuadamente insuflados, sin imágenes de condensación ni nódulos mayor de 5 mm de diámetro. Enfisema leve centrolobulillar y paraseptal bilateral de predominio en ambos lóbulos superiores. Esqueleto torácico sin lesiones traumáticas ni infiltrativas evidentes.

IMPRESIÓN DIAGNÓSTICA:
Examen sin evidencias de tromboembolismo pulmonar. Leve enfisema centrolobulillar y paraseptal bilateral. Engrosamiento de las paredes de los bronquios segmentarios con escaso contenido mucoso de preobable origen inflamatorio-infeccioso